INFORME DE TC DE TÓRAX
HALLAZGOS: Árbol tráqueo-bronquial principal permeable. Grandes vasos mediastínicos de trayecto y calibre normal. Ateromatosis aortica. Pulmones bien insuflados. Ambos campos pulmonares presentan condensaciones irregulares de predominio basal y periferico, respetando los segmentos superiores y sin desarrollo de panal. Existen algunas bronquiolectasias por tracción en los segmentos basales. Al comparar con el examen de 30 abril 2012, impresiona el aumento del compromiso condensante en los segmentos ya comprometidos, sin existir nuevos focos de condensación. Ha aumentado el derrame pleural bilateral Leve derrame pleural bilateral. Múltiples linfonodos mediastínicos, el mayor de 8 mm de diámetro menor. Corazón de tamaño normal.
IMPRESIÓN: Múltiples focos de condensaciones de predominio periférico y basal, irregulares, que han aumentado de respecto a examen previo. Considerar COP. Leve derrame pleural bilateral que ha aumentado respecto a examen previo. Ateromatosis aortica